Informe de TC de tórax
Hallazgos: Se logra adecuado contraste a nivel de arteria pulmonar y ramas segmentarias. No se observan defectos de llene sugerentes de trombos. La arteria pulmonar y sus ramas se encuentran aumentadas de calibre, con diámetro de 33 mm en el tronco de la pulmonar. Corazón aumentado de tamaño a expensas de las cámaras derechas, con relación VD/VI mayor a 1. Hay desviación septal hacia la izquierda y al menos moderado reflujo de contraste a venas hepáticas. No se observa trombo intracavitario. Aorta de trayecto y calibre normales. Placas de ateroma con calcificaciones aórticas, de la arteria subclavia izquierda y en las coronarias. Arterias bronquiales prominentes. Árbol tráqueo-bronquial principal permeable. Pulmones sin imágenes de condensación ni nódulos sólidos mayores de 4 mm. Opacidades centrolobulillares en vidrio esmerilado difusamente distribuidas. Discreto engrosamiento liso de los septos interlobulillares en ambos campos pulmonares. No se observa derrame pleural. No se observa linfonodos mediastínicos aumentados de tamaño.
Impresión: Examen negativo para tromboembolismo pulmonar. Signos de hipertensión pulmonar asociados a importante dilatación de las cavidades derechas. Signos sugerentes de edema intersticial. Las opacidades centrolobulillaeres en vidrio esmerilado pueden corresponder a edema o a manifestación propia de la hipertensión pulmonar. Ateromatosis aórtica, de vasos supraaórticos y coronarios.